Tomografía computada de tórax

Descripción de hallazgos:
Árbol traqueo-bronquial principal permeable. Opacidades nodulares centrolobulillares en vidrio esmerilado apicales derechas. Engrosamiento del intersticio axial, más evidente en el lóbulo superior derecho. Bandas densas de aspecto cicatricial en língula y lóbulo medio. Leve derrame pleural bilateral, mayor a izquierda. Se observa un defecto de llene y dilatación de las ramas de la arteria pulmonar para los segmento basal posterior del LID y basal lateral del LII. Cámaras cardiacas de tamaño conservado, con relación VD/VI < 1. Grandes vasos mediastínicos de trayecto y calibre normales. El tronco de la arteria pulmonar mide 27 mm. Calcificaciones parietales aórticas. Numerosas adenopatías hiliares y mediastínicas formando conglomerados, que comprometen todos los grupos ganglionares a estos niveles. Lesiones líticas en los cuerpos vertebrales de C7, T7 y T9.

Impresión:
Conglomerados de adenopatías hiliares y mediastínicas, de aspecto neoplásico y signos de compromiso del conectivo linfático del LSD. Tromboembolismo pulmonar agudo que compromete los segmentos basal posterior del LID y basal lateral del LII, sin signos de sobrecarga ventricular. Leve derrame pleural bilateral, mayor a izquierda. Lesiones líticas en los cuerpos vertebrales de C7, T7 y T9, con aspecto de implantes secundarios.